Informe de TC de tórax
Hallazgos: Árbol tráqueo-bronquial principal permeable. Grandes vasos mediastínicos de trayecto y calibre normal. Esclerosis valvular aórtica. Calcificaciones parietales aórticas. Pulmones bien insuflados. Enfisema moderado centrolubular y paraseptal en ambos lóbulo superiores. Patrón de opacidades reticulares finas asociadas a bronquiectasias por tracción, de localización subpleural, que comprometen preferentemente los lóbulos inferiores, con predominio periférico. Derrame pleural escaso a izquierda. Linfonodos subcarinales de menos de 10 mm Cardiomegalia. Pericardio sin alteraciones.
Impresión diagnóstica: Enfermedad pulmonar difusa con patrón de enfisema asociado a fibrosis. Derrame pleural laminar. Cardiomegalia. Calcificaciones parietales aórticas. Esclerosis valvular aórtica sugerentes de valvulopatía.